Informe de TC de tórax
Hallazgos: Vía aérea central permeable. No se observa focos de condensación ni nódulos sospechosos. Derrame pleural laminar izquierdo. Corazón de tamaño normal. No se observa derrame pericárdico. Grandes vasos mediastínicos de trayecto calibre normales. Adenopatías paraesofágicas inferiores de hasta 13 mm. Pequeños nódulos paracardíacos izquierdo de hasta 6 mm. Aumento de tamaño de la glándula tiroides con múltiples nódulos bilaterales, el de mayor tamaño dependiente de la porción caudal del lóbulo tiroideo derecho, de realce heterogéneo, que mide 32 mm y se extiende hacia el mediastino superior, desplazando la tráquea y el esófago a izquierda. Reservorio de quimioterapia en el espesor del tejido celular subcutáneo de la región pectoral derecha, asociado a burbujas de gas en las partes blandas adyacentes, posiblemente en contexto de instalación reciente, con extremo distal en vena cava superior. No se observa lesiones óseas infiltrativas.
Impresión: Adenopatías paraesofágicas inferiores y paracardíacas izquierdas. Bocio nodular endotorácico. Mínimo derrame pleural izquierdo.